Informe de TC de tórax
Hallazgos: Árbol traqueo bronquial principal permeable. Extenso compromiso pulmonar difuso caracterizado por aumento de la densidad en vidrio esmerilado, que se distribuye preferente en lóbulos superiores, área de condensación de pequeño tamaño en segmento anterior del lóbulo superior izquierdo. Pequeñas bulas sub pleurales en ambos vértices pulmonares, mayor a derecha. En el mediastino no se encontró adenopatías. El tronco de la arteria pulmonar es de mayor calibre que la aorta ascendente sin bien su diámetro máximo se encuentra dentro de límites normales (2,4 cm). Corazón de tamaño normal. Pericardio fino y sin derrame. No hay derrame pleural. No observo adenopatías mediastínicas.
Impresión: En los hallazgos descritos a nivel pulmonar plantean como primera posibilidad una infección por germen oportunista. Aumento relativo del calibre de la arteria pulmonar, se sugiere descartar hipertensión pulmonar.